Informe de TC de tórax

Hallazgos:
Árbol tráqueo-bronquial principal permeable. Grandes vasos mediastínicos de trayecto y calibre normal. Tronco de la arteria pulmonar mide 30mm. Pulmones bien insuflados, sin imágenes de condensación ni nódulos. No se observa derrame pleural. Linfonodos paratraqueales derechos e izquierdo y subcarinales, paraaorticos, aorto-pulmonares, hiliares, axilares y cervicales del grupo II, aumentados de tamaño, de hasta 12 mm. Adenopatías retroperitoneales, paraorticas de hasta 19 mm en su eje menor. Corazón de tamaño normal. Ateromatosis aortica.

Impresión diagnóstica:
Adenopatías cevicales, rmediastínicas, axilares y retroperitoneales. Ateromatosis aortica.